TC de tórax
Hallazgos: Árbol tráqueo-bronquial principal permeable. Grandes vasos mediastínicos de trayecto y calibre normal. Placas calcificadas en las paredes aorticas. Pulmones bien insuflados, sin sombras de condensación . Nódulo de 4 mm en el segmento apicoposterior del lobulo superior izquierdo. Nódulo de 3 mm en la língula. Nódulo de 4 mm en el segmento basal posterior del lobulo inferior derecho. No se observa derrame pleural. Linfonodo mediastínico paratraqueal superior derecho de 9 mm. Linfonodo paratraqueal inferior derecho de 8 mm. Corazón de tamaño normal.
Impresión: Nódulos pulmonares de naturaleza indeterminada.